TC de tórax
Descripción de hallazgos: Árbol tráqueo-bronquial principal permeable. Pulmones poco insuflados, sin imágenes de condensación. Atelectasias subsegmentarias de lóbulos inferiores y língula. Tenues opacidades en vidrio esmerilado en lóbulos inferiores, que impresionan secundarias a hipoinsuflación. Nódulos de hasta 3 mm (5) en el segmento apical del lóbulo superior derecho. Nódulo de 3 mm en el segmento posterior del lóbulo superior derecho. Nódulo de 2 mm en segmento apicoposterior del lóbulo superior izquierdo. Nódulos de 2 mm en segmento anterior del lóbulo superior izquierdo. Nódulo de 3 mm en el segmento inferior de la língula. No se observa derrame pleural. Aorta elongada y discretamente dilatada, con abundantes placas ateromatosas calcificadas. aorta. Tronco de la arteria pulmonar de calibre normal. No se observa linfonodos mediastínicos aumentados de tamaño. Corazón de tamaño normal. Catéter venoso subclavio derecho con extremo en vena cava superior. Prótesis mamarias bilaterales sin signos de rotura.
Impresión diagnóstica: Nódulos pulmonares de naturaleza indeterminada. Atelectasias subsegmentarias de língula y lóbulos inferiores. Ateromatosis cálcica aórtica.